HALLAZGOS:
Vía aérea principal permeable. Leve engrosamiento bronquial. No se observa imágenes de condensación. Nódulo calcificado de 4 mm (imagen 198) en el segmento lateral del LM, benigno. Opacidades en vidrio esmerilado bilaterales de distribución basal y posterior, posiblemente secundarias a hipoinsuflación. Superficies pleurales y pericardio sin alteraciones. Corazón de tamaño normal. Calcificaciones gruesas en la válvula aórtica. Ateromatosis de vasos coronarios. Grandes vasos mediastínicos permeables, de calibre normal. El tronco de la arteria pulmonar mide 27 mm. Ateromatosis aórtica y de vasos supraaórticos. No se observan linfonodos mayores de 10 mm. Lesiones escleróticas de aspecto no agresivo en algunos arco costales posteriores derechos, el mayor en el 5° arco, mide 7 mm. Nódulo tiroideo hipodenso en el lóbulo izquierdo de 7 mm.

IMPRESIÓN DIAGNÓSTICA:
Valvulopatía aórtica. Ateromatosis aortocoronaria.